Informe de TC de tórax

Hallazgos:
Lobectomía inferior izquierda. En el parénquima pulmonar no se observan nódulos. Granuloma calcificado en el lóbulo superior y otro en el lóbulo inferior derecho de 2 - 3 mm. No se observan focos de condensación ni signos de neumopatía intersticial. Grandes vasos de configuración y calibre conservado. Ateromatosis aórtica. Corazón de tamaño normal. No se observan linfonodos hiliares ni mediastínicos aumentados de tamaño. Glándulas suprarrenales normales. No se observan lesiones óseas.

Impresión:
Ca pulmonar operado, sin signos de recidiva intratorácica.